TC DE TÓRAX
HALLAZGOS: Artefacto de movimiento en bases pulmonares. Examen técnicamente adecuado, con buena opacificación de la arteria pulmonar y sus ramas. No se observan defectos de llene en el árbol arterial pulmonar compatibles con trombos. Tronco de la arteria pulmonar de 29 mm de diámetro. Cámaras cardiacas de tamaño conservado, con relación VD/VI < 1. Grandes vasos mediastínicos de calibre y trayecto conservados. Placas de ateroma calcificadas en el arco aórtico, origen de los vasos supraaórticos y en las arterias coronarias. No se observan linfonodos mediastínicos aumentados de tamaño. Superficies pleurales y pericardio sin alteraciones. Árbol traqueo-bronquial principal permeable. No se observan imágenes de condensación ni nódulos de carácter sospechoso. Esqueleto torácico sin lesiones traumáticas ni infiltrativas evidentes. Catéter de diálisis tunelizado, con extremo distal insinuado en la aurícula derecha. Disminución difusa de la densidad del parénquima hepático, compatible con esteatosis. Bazo aumentado de tamaño mide hasta 153 mm de diámetro. Nódulos suprarrenales bilaterales visibles en estudios previos, compatibles con adenomas.
IMPRESIÓN: Examen sin evidencias de tromboembolismo pulmonar. Ateromatosis aortocoronaria.